HALLAZGOS:
Vía aérea principal permeable. Leve engrosamiento parietal bronquial. No han aparecido nódulos sospechosos. No se identifican focos de condensación, persisten las pequeñas opacidades parenquimatosas en vidrio esmerilado en ambos lóbulos superiores y en el lóbulo medio. No se observa derrame pleural ni neumotórax. Corazón de tamaño normal, sin derrame pericárdico. Grandes vasos mediastínicos de trayecto y calibre normal. Ateromatosis aórtica con algunas placas calcificadas en el arco, sin cambios. No se aprecian adenopatías mediastínicas. Nódulo tiroideo derecho sin cambios de tamaño. No se observan lesiones óseas traumáticas ni destructivas. Reservorio de quimioterapia en hemitórax izquierdo, con catéter con extremo distal en vena cava superior.

IMPRESIÓN:
Sin evidencia de diseminación secundaria en el tórax de primario conocido. Pequeñas opacidades en vidrio esmerilado de ambos lóbulos superiores y lóbulo medio, sugerentes de bronquiolitis respiratoria, asociadas a hábito tabáquico. Ateromatosis aórtica. Nódulo tiroideo derecho.